TC DE TÓRAX
HALLAZGOS: Vía aérea principal permeable. No se observan focos de condensación. Finas bandas atelectásicas en los lóbulos inferiores. No se observa derrame pleural. Grandes vasos mediastínicos de calibre conservado. Corazón de tamaño normal. Linfonodos mediastínicos de tamaño normal. Catéter venoso subclavio izquierdo con extremo en vena cava superior.
IMPRESIÓN DIAGNÓSTICA: Examen sin hallazgos patológicos.